HALLAZGOS: Árbol traqueo-bronquial principal permeable. Regresión de los focos de condensación pulmonar bilaterales y del foco de condensación apical izquierdo. Persisten algunos focos de relleno alveolar bilaterales, de menor tamaño y densidad. Leve mayor extensión en base izquierda. Lesiones quísticas bilaterales persisten de similares características, siendo de similar tamaño y número, que se distribuyen en forma difusa y bilateral. Vidrio esmerilado ha disminuido globalmente y algunos han evolucionado a relleno alveolar de menor extensión. Se observa leve neumotórax derecho, presente desde radiografía previa de 28.11.2016. Ya no se identifica neumotórax izquierdo. Superficies pleurales y pericardio sin alteraciones. Corazón de tamaño normal. Grandes vasos mediastínicos de trayecto y calibre normales. Placas calcificadas marginales en el arco aórtico, sin cambios. Defecto de llene de la vena subclavia derecha, posiblemente por falta de tiempo desde inyección del contraste. Adenopatías mediastínicas de menor tamaño que en estudio previo. Esqueleto torácico sin lesiones traumáticas ni infiltrativas evidentes. Catéter venoso central en vena innominada y extremo distal en vena cava superior.
IMPRESIÓN DIAGNÓSTICA: Disminución de los focos de condensación y vidrio esmerilado bilaterales. Pequeño foco de reciente aparición basal izquierdo. Lesiones quísticas-neumatoceles bilaterales, estables desde tomografía previa. Disminución del tamaño de las adenopatías mediastínicas. Leve neumotórax derecho.